TOMOGRAFÍA COMPUTADA DE TÓRAX
DESCRIPCIÓN DE HALLAZGOS: Vía aérea principal permeable. No se observan imágenes de condensación ni nódulos pulmonares sospechosos. Superficies pleurales y pericardio sin alteraciones. Corazón de tamaño normal. Calcificaciones en vasos coronarios, en región sinusal y plano valvular aórtico. Grandes vasos mediastínicos de calibre normal. Placas calcificadas aórticas y en vasos supraaórticos. No se observan linfonodos mediastínicos mayores de 10 mm. No se aprecia lesiones óseas destructivas en el esqueleto torácico. Fractura antigua del aspecto lateral del segundo arco costal izquierdo. Aumento de tamaño de glándula tiroides, con pequeños nódulos bilaterales y calcificaciones derechas. Cambios postquirúrgicos de by-pass gástrico. Nódulos suprarrenales bilaterales de hasta 22 mm, ambos con densidad menor a 10 UH en este estudio no contrastado.
IMPRESIÓN: En este control no se identifican nódulos pulmonares ni focos de condensación. Ateromatosis aortocoronaria y de vasos supraaórticos. Bocio multinodular. Puede ser mejor caracterizar con ecografía de estimarse clínicamente necesario. Nódulos suprarrenales bilaterales, con las características de adenomas.